Tomografía computada de tórax

Hallazgos:
Vía aérea central permeables, sin lesiones. Cambios por resección parcial nódulo inferior izquierdo. No observo derrame ni engrosamiento pleural. No observo nódulos pulmonares sospechosos Área en vidrio esmerilado mal delimitada en la periferia del lóbulo superior derecho, sin cambios con respecto a estudio previo. No observo adenopatías mediastínicas o hiliares. Corazón y vasos del mediastino de calibre y trayecto normal. No observo lesiones óseas sospechosas. Moderado enfisema pulmonar.

Impresión:
Sin evidencias de diseminación torácica. Moderado enfisema pulmonar. Cicatriz lóbulo inferior izquierdo. Ateromatosis aórtica.